TOMOGRAFÍA COMPUTADA DE TÓRAX
HALLAZGOS: Se logra adecuado contraste a nivel de arteria pulmonar y sus ramas segmentarias. Se identifican defectos de llene en arteria pulmonar para los segmentos anterior y posterior del lóbulo superior y basal posterior del inferior derechos, medial del lóbulo medio y segmentos superior de la língula y basal posterior del lóbulo inferior izquierdos Arteria pulmonar de calibre normal, mide hasta 18 mm de diámetro máximo. La relación ventrículo derecho - ventrículo izquierdo es menor a 1 y no se observa desviación del tabique interventricular hacia la izquierda. Aorta toráxica, troncos arteriales supra aorticos y arteria pulmonar de calibre normales y permeables. Corazón de tamaño normal, sin derrame pericardico. Árbol tráqueo-bronquial principal de calibre normal y permeable. Pulmones bien insuflados, sin condensación ni nódulos. No hay derrame pleural ni neumotórax. No se observa linfonodos mediastínicos mayores a 10 mm.
IMPRESIÓN DIAGNÓSTICA: Hallazgos compatibles con tromboembolismo pulmonar en los segmentos descritos, sin signos de sobrecarga del ventrículo derecho.